INFORME DE TC DE TÓRAX
DESCRIPCIÓN DE HALLAZGOS: Tráquea y bronquios principales permeables. Tenue opacidad reticular intra lobulillar periférica - Basal, sin panalización ni bronquiectasias asociadas. Nódulo del LSI, de 4 mm (imagen 46). En el mediastino no se demostró adenopatía, corazón y grandes vasos de calibre normal. Diminuta calcificación en válvula aórtica. No hay derrame pleural, ni pericárdico. Superficies pleurales normales. Opacidades periféricas en ambos vértices pulmonares de aspecto residual.
IMPRESIÓN: Tenues opacidades reticulares que sugieren una enfermedad pulmonar intersticial incipiente, no observo cambios característicos de sarcoidosis. Nódulo pulmonar indeterminado.